Informe de TC de tórax
Hallazgos: Tráquea y bronquios principales permeables. Engrosamiento difuso de las paredes bronquiales. No se observa bronquiectasias. Nódulo de 4 mm en lóbulo inferior izquierdo (imagen 128). Nódulo cisural triangular a derecha (imagen 77). Tenue opaciadad en vidrio esmerilado periférico en lóbulo superior derecho de aspecto inflamatorio. Los ganglios del mediastino se observan levemente aumentados de tamaño en la región paratraqueal, alcanzando hasta 9 mm, en hilio pulmonar derecho. No observo adenopatías confluentes. En ambas regiones axilares se observa numerosos ganglios con hilio adiposo conservado y de tamaño en límites normales. Las imágenes del abdomen superior muestran una imagen quística en el hígado.
Impresión diagnóstica: Engrosamiento difuso de las paredes bronquiales. Tenues opacidades en vidrio esmerilado, especialmente hacia el lóbulo superior derecho, de aspecto inflamatorio. Adenopatías mediastínicas, posiblemente reactivas. Pequeños nódulos pulmonares de aspecto indeterminado.